Tomografía computada de tórax
Hallazgos: Aorta torácica de calibre y trayecto conservados en todos sus segmentos. No se reconoce de dilataciones aneurismáticas, flaps de disección ni estenosis. Vasos supraaórticos permeables, con adecuado origen. No se observa dilatación de las arterias bronquiales. Tampoco se aprecia signos de sangrado activo. Tronco de la arteria pulmonar de 22 mm de diámetro. Corazón de tamaño normal. Leve derrame pericárdico. No se identifica linfonodos mediastínicos aumentado de tamaño. Superficies pleurales sin alteraciones. Árbol traqueo-bronquial principal con escasas impactaciones mucosas, mayor en bronquio principal y ramas lobares derechas. Traqueostomía permeable a 32 mm de la carina, sin evidencia de impactaciones mucosas. Múltiples opacidades con atenuación en vidrio esmerilado parcheadas en ambos bases pulmonares, de predominio los segmentos basales posteriores. En el segmento apicoposterior del lóbulo superior izquierdo, a nivel paracisural, se identifica un nódulo sólido de bordes parcialmente definidos, que realzan forma heterogénea tras administración del medio contraste, mide 21 mm de diámetro mayor. (Imagen 96, serie 4). Esqueleto torácico sin lesiones traumáticas ni destructivas. Incidentalmente en los segmentos abdominales visibles se identifica dilatación de asas intestinales.
Impresión diagnóstica: AngioTC de tórax sin evidencia de sangrado activo. Permeabilidad de la traqueostomía, con escasas impactaciones mucosas del árbol traqueo-bronquial principal. Opacidades pulmonares bibasales con atenuación en vidrio esmerilado, de carácter inespecífico. Considerar hemorragia alveolar dentro del diagnòstico diferencial, correlacionar con exámenes de laboratorio. Nódulo pulmonar sólido en el LSI, que puede tener origen inflamatorio o neoplásico. Derrame pericárdico de leve cuantía. Dilatación asas intestinales que no se puede caracterizar adecuadamente.